Informe de TC de tórax

Descripción de hallazgos:
Árbol traqueo-bronquial principal permeable. Pequeño divertículo traqueal de 2 mm en la pared posterolateral derecha. En la periferia del segmento posterior del lóbulo superior derecho, se observa una imagen cavitada de 29 x 32 mm, (Imagen 116) de bordes bien definidos y parcialmente espiculados, con algunos finos tabiques en su interior, sin compromiso vascular ni infiltración a la pared torácica. No se observa otros nódulos ni imágenes de condensación. Bandas atelectásicas lingulares. Leve enfisema paraseptal y centrolobilillar. Superficie pleural y pericardio sin alteraciones. Corazón de tamaño normal. Grandes vasos mediastínicos de calibre y trayecto conservados. Ateromatosis calcificada aórtica y de vasos coronarios. No se observa linfonodos mediastínicos aumentados de tamaño. Secuelas de fracturas de arcos posteriores desde séptima a décima costillas izquierdas. No se observan lesiones infiltrativas. Pequeña hernia hiatal.

Impresión:
Lesión cavitada del LSD, que dentro de los diagnósticos diferenciales considerar como primera posibilidad un origen neoplásico, y menos probablemente inflamatorio-infeccioso o granulomatoso. Leve enfisema paraseptal y centrolobulillar. Ateromatosis calcificada aortica y de vasos coronarios.